TC DE TÓRAX
DESCRIPCIÓN DE HALLAZGOS: Árbol tráqueo-bronquial principal permeable. Grandes vasos mediastínicos de trayecto y calibre normal. Pulmones bien insuflados, sin areas de condensación. Nódulo de 3.5 mm en el segmento lateral del lóbulo inferior derecho. Nódulo de 3 mm en el segmento lingular superior. Nódulo de 3 mm en el segmento lateral del lóbulo inferior izquierdo. Nodulos calcificados inferiores a 3 mm. en lobulos superiores. No se observa derrame pleural. No se observa linfonodos mediastínicos aumentados de tamaño. Corazón de tamaño normal. Finas calcificaciones al arco aórtico.
IMPRESIÓN: Nódulos pulmonares de naturaleza indeterminada.